Informe de TC de tórax

Hallazgos:
Árbol traqueo-bronquial principal permeable. No se observa imágenes de condensación ni nódulos sospechosos. Leve derrame pleural y cisural izquierdo con una atelectasia pasiva adyacente, sin cambios significativos. Corazón de tamaño normal. No se observa derrame pericárdico. Grandes vasos mediastínicos de calibre y trayecto conservados. No se observa linfonodos mediastínicos aumentados de tamaño. Esqueleto torácico sin lesiones traumáticas ni infiltrativas evidentes. Tiroides aumentada de tamaño en forma difusa, con algunas imágenes nodulares hipodensas bilaterales. Cambios quirúrgicos gástricos. Hígado aumentado de volumen y de estructura heterogénea.

Impresión diagnóstica:
Leve derrame pleural izquierdo y atelectasia pasiva adyacente. Bocio nodular.